Tomografía computada de tórax
Hallazgos: Árbol traqueo-bronquial principal permeable. Disminución del volumen pulmonar. Múltiples focos de condensación y algunas áreas con atenuación en vidrio esmerilado parcheados bilaterales de distribución peribroncovascular y periférica, de predominio izquierdo. Leve engrosamiento septal liso de predominio en el segmento lateral del lóbulo medio. Moderado derrame pleural bilateral, mayor a derecha, el cual se encuentra loculado. Leve derrame pericárdico. Corazón aumentado de tamaño. Ateromatosis calcificada de las arterias coronarias. Grandes vasos mediastínicos de calibre conservado. Ateromatosis calcificada del origen de los vasos supraaórticos y en la aorta. Adenopatías mediastínicas paratraqueales superiores e inferiores bilaterales y subcarinal de hasta 15 mm. Espondilosis dorsal. Esqueleto torácico sin lesiones traumáticas ni infiltrativas evidentes. En los segmentos abdominales visibles se identifica disminución de tamaño renal e imágenes de aspecto quística bilaterales de hasta 60 mm.
Impresión: Extensa neumonía multifocal. Moderado derrame pleural bilateral, mayor a derecha, este último con signos de loculación. Adenopatías mediastínicas. Leve derrame pericárdico. Ateromatosis calcificada aortocoronaria.